Informe de TC de tórax

Antecedentes clínicos de disnea. Hallazgos. Tráquea y bronquios de calibre normal. Engrosamiento de las paredes bronquiales bilaterales y algunos tapones mucosos. Focos parcheados en vidrio esmerilado peribroncovasculares asociado a nódulos centrolobulillares y patrón árbol en brote bilateral. Determinan focos de condensación en lóbulo medio y en ambos lóbulos inferiores. No se observa derrame pleural. Corazón de tamaño normal. Calcificaciones en arteria coronaria asociado a stent en DA y coronaria derecha. Arteria pulmonar de calibre conservado. Aorta de calibre y trayecto normal, con placa ateroma calcificadas en el cayado. Tronco vasculares supraaórticos de calibres normales. No se identifican adenopatías en el mediastino. Cambios degenerativos de la columna dorsal. No hay evidencias de lesiones óseas destructivas. Cálculos de 4 mm en grupo calicial medio y superior renal izquierdo.

Impresión diagnóstica:
Focos de condensación multifocal y rellene bronquiolar bilateral que probablemente corresponda a fenómenos inflamatorio - Infecciosos en evolución. Ateromatosis aortocoronaria. Nefrolitiasis izquierda.